Informe de TC de tórax

Hallazgos:
Tráquea y bronquios principales permeables. No observo bronquiectasias. Moderado enfisema pulmonar. Gruesas cicatrices parenquimatosas retráctiles en los vértices pulmonares, y la língula. Focos parchados de relleno alveolar y en vidrio esmerilado en ambos lóbulos inferiores probablemente de origen inflamatorio. Atelectasia plana cicatrizal en segmento lingular inferior. Se ha resuelto el nódulo con realce en anillo del LSD descrito en estudio previo. No observo adenopatías. Ganglios calcificados en el mediastino. Calcificación de la aorta torácica. Corazón de tamaño normal.

Impresión:
Moderado enfisema pulmonar. Focos en vidrio esmerilado y de relleno alveolar en lóbulos inferiores probablemente de origen inflamatorio. Cicatrices parenquimatosas retráctiles en especial en ambos lóbulos superiores.